TC de tórax

Hallazgos:
Traqueostomía con extremo distal de cánula a 50 mm de la carina. Árbol traqueobronquial principal permeable. Pulmones adecuadamente insuflados. No se identifican imágenes de condensación ni nódulos pulmonares sospechosos. Nódulo ovalado con calcificación parcial del lóbulo superior derecho (imagen 124) de aspecto benigno. Tenues opacidades peribronquiales en el segmento inferior de la língula de aspecto inflamatorio. Superficies pleurales y pericardio sin alteraciones. Corazón de tamaño normal. Grandes vasos mediastínicos de trayecto y calibre normales. Ateromatosis aórtica. No se observan adenopatías por deterioro de tamaño. Fractura por compresión en cuerpo vertebral de D5. Cambios degenerativos en columna dorsal. Hernia hiatal por deslizamiento.

Impresión:
Sin evidencia de diseminación torácica. Fractura por compresión en cuerpo vertebral de D5. Hernia hiatal.